TC DE TÓRAX

HALLAZGOS:
Árbol tráqueo-bronquial principal permeable. Grandes vasos mediastínicos de trayecto y calibre normal. Pulmones sin focos de condensación. Nódulo de 10 mm en el segmento superior del LID. Fenómenos atelectásicos en segmento posteriores. No se observa derrame pleural. No se observa linfonodos mediastínicos aumentados de tamaño. Corazón de tamaño normal. Calcificaciones parietales a nivel del arco aortico, aorta descendente y arterias coronarias

IMPRESIÓN DIAGNÓSTICA:
Nódulo pulmonar derecho de naturaleza indeterminada. Aterosclerosis aórtica y coronaria